Tomografía computada de tórax
Hallazgos: Se obtiene adecuado contraste a nivel de arteria pulmonar. Existe defecto de llene endoluminal en la arterias segmentarias y subsegmentarias basal posterior derecha y subsegmentarias medial y lateral del lóbulo medio derecho, compatibles con trombos. El diámetro de la arteria pulmonar es de calibre normal, mide 24 mm. La relación entre el diámetro del ventrículo derecho y el diámetro del ventrículo izquierdo es menor a 1, tampoco se ve desviación del tabique interventricular hacia la izquierda. Cavidades cardíacas de características habituales. Aorta de trayecto y calibre normales. Linfonodos mediastinicos aumentados de tamaño de hasta 10 mm paratraqueales bilaterales y paraaorticos izquierdos y subcarinales . Linfoadenopatias hiliares bilaterales. Tráquea y bronquios principales permeables. Existe compromiso intersticial periférico basal posterior bilateral, asociado a lesiones quísticas en configuración de panal de abeja y bronquiolectasias por tracción, que pudiesen corresponder a áreas de fibrosis pulmonar. Disminución de volumen asociado a bronquiectasias de tracción en el segmento anterior del lóbulo superior izquierdo y en la língula de aspecto cicatricial. Opacidad masiforme con contornos especulados en el segmento basal posterior del lóbulo inferior izquierdo, mide 3.7 x 4.3cm.Se identifica dos nodulos el mayor de 8mm cercanos a esta lesión, no estan calcificados, podrian corresponder a lesiones satelites.
Impresión diagnóstica: Tromboembolismo pulmonar a derecha , sin signos de sobrecarga ventricular actual. Signos de Fibrosis pulmonar. Fenómenos de aspecto cicatricial en el segmento anterior del lóbulo superior izquierdo y en la língula. Opacidad masiforme a izquierda, de naturaleza indeterminada. Adenopatias mediastinicas e hiliares.